Hallazgos: Árbol traqueo-bronquial principal permeable. Extenso vidrio esmerilado difuso bilateral de predominio perihiliar, simétrico, con respeto de las bases y regiones subpleurales. También se identifican algunos pequeños focos de condensación lóbulos inferiores y trazas de enfisema centroacinar. No se identifica nódulos sospechosos. Superficies pleurales y pericardio sin alteraciones. Aumento de tamaño del VD, con una relación VD/VI mayor a 1. Dilatación del tronco de la arteria pulmonar, mide 33 mm, con una relación Arteria Pulmonar/Aorta mayor a 1. Resto de grandes vasos mediastínicos de trayecto y calibre normales. Adenopatías mediastínicas e hiliares bilaterales, la mayor de ellas paratraqueal inferior derecha de 12 mm. Esqueleto torácico sin lesiones de aspecto agresivo.
Impresión diagnóstica: Extenso vidrio esmerilado bilateral, que impresiona en contexto inflamatorio-infeccioso. Considerar dentro de los diagnósticos infección por gérmenes oportunistas. Adenopatías mediastínicas e hiliares bilaterales. Signos tomográficos de hipertensión pulmonar.